DESCRIPCIÓN DE HALLAZGOS:
Tráquea y bronquios permeables. Tubo de traqueostomía bien posicionado. Al comparar con estudio anterior ha aumentado levemente el derrame pleural bilateral y las opacidades atelectásicas basales posteriores. Los tubos de drenaje derecho sin cambios de posición. Ha aumentado muy levemente el neumotórax derecho. Grandes vasos y corazón sin cambios. Vía venosa en vena cava superior. Persiste imagen de gas periesofágico inferior de similares características y cuantía a lo observado en estudio previo. No se observan colecciones líquidas. No se observan filtración de contraste desde el lumen del esófago. Sonda enteral avanzada al abdomen. Enfisema de la pared torácica de menor cuantía que en estudio anterior.